TOMOGRAFÍA COMPUTADA DE TÓRAX
DESCRIPCIÓN DE HALLAZGOS: Adecuado contraste de la arteria pulmonar y sus ramas principales, no se identifica defectos de llenado que sugieran trombos. Tronco de la arteria pulmonar de calibre normal. Corazón de tamaño conservado, no se observa derrame pericárdico. Aorta torácica permeable de calibre normal. No se identifican adenopatías ni derrame pleural. Vía aérea principal permeable. Atelectasia de gran parte de los lóbulos inferiores. No se observa focos de condensación. Sin lesiones óseas de carácter agresivo.
IMPRESIÓN: Sin evidencia de tromboembolismo pulmonar.